Hallazgos: Examen técnicamente adecuado, con buena opacificación de la arteria pulmonar y sus ramas. No se observan defectos de llene en el árbol arterial pulmonar compatibles con trombos. Tronco de la arteria pulmonar de 23 mm de diámetro. Corazon aumentado de tamaño con cámaras cardiacas, con relación VD/VI < 1. Como variante anatómica destaca origen de la arteria carótida comun izquierda a partir del tronco braquiocefálico. Ateromatosis cálcica de aórta y de troncos supra-aórticos. No se observan linfonodos mediastínicos aumentados de tamaño. Leve derrame pleural pleural bilateral. Moderado derrame pericardico. Árbol traqueo-bronquial principal permeable, con algunas secreciones en traquea. No se observan imágenes de condensación. Engrosamiento septal liso en ambos campos pulmonares de predominio en lobulos inferiores. Imagenes en vidrio esmerilado con matron de mosaico de perfusion. Tenue patron reticular fino periferico, sin areas de panalización. Esqueleto torácico sin lesiones traumáticas ni infiltrativas evidentes. Lóbulo tiroideo derecho aumentado de tamaño. Imagenes quisticas renales bilaterales. Hidronefrosis leve a izquierda.
Impresión: Examen sin evidencias de tromboembolismo pulmonar. Cardiomegalia. Leve derrame pleural bilateral. Moderado derrame pericardico. Engrosamiento del intersticio periferico que impresiona de origen congestivo. Discretos elementos de fibrosis bilateral. Ateromatosis cálcica de aórta y de troncos supra-aórticos Hidronefrosis leve a izquierda.